Hallazgos:
Colección mediastínica retroesternal, de un espesor de 6 mm, de menor tamaño con respecto al examen previo, de pared engrosada. Han disminuido significativamente de tamaño el hematoma extrapleural derecho y engrosamiento de la pared toracica. Fracturas costales parcialmente consolidadas de 7o y 8vo arcos derechos. Arbol traqueobronquial permeable, de calibre conservado. Persiste derrame pleural bilateral con realce de hojas pleurales, aunque de menor cuantía con respecto al examen previo, asociado a bandas atelectásicas que predominan en ambas bases. Lesión tubular hipodensa en LID, posiblemente hematoma en trayecto de drenaje. No observo focos de condensación ni neumotórax. Persisten linfonodos paratraqueales superiores, inferiores, subaórtico y subcarinales, de menor tamaño con respecto al examen previo. Grandes vasos de trayecto y calibre conservado. Corazón de tamaño normal. Incidentalmente se ve convexidad de la cuerda vocal izquierda.

Impresión:
Control de colecciones mediastínicas, de menor tamaño con respecto al examen previo. Derrame pleural bilateral, de menor tamaño. Resolucion de hematoma extrapleural derecho.